Descripción de hallazgos:
Se cuenta con tomografía computada realizada en otro centro, la que muestra extensos focos de condensación en ambos campos pulmonares. Los focos de condensación han disminuido, siendo reemplazados por aumento de la densidad en vidrio esmerilado y retículo intra lobulillar, comprometiendo los dos tercios inferiores de ambos campos pulmonares. Hacia las bases persisten áreas de ocupación del espacio alveolar, de distribución peri bronco vascular centrales y periféricas. En algunas zonas este compromiso está acompañado de dilatación de estructuras bronquiales lo que sugiere algún grado de organización o fibrosis. Derrame pleural laminar bilateral. Arbol tráqueo bronquial principal permeable. El mediastino medio y anterior se observan algunos linfonodos discretamente aumentados de tamaño. Calcificaciones parietales aórticas. Discreto derrame pericárdico. No se observa dilatación del esófago.

Impresión diagnóstica:
Los hallazgos descritos pueden tener relación con un cuadro infeccioso multifocal en resolución, con áreas de fibrosis residual. Los focos de condensación de las bases pueden corresponder a neumonia organizada post infecciosa .